Descripción de hallazgos: Árbol tráqueo-bronquial principal permeable. Grandes vasos mediastínicos de trayecto y calibre normal. No se observa linfonodos mediastínicos aumentados de tamaño. Opacidades lineales irregulares en ambos ápices pulmonares de aspecto residual. Imagen hipodensa redondeada subpleural a nivel lingular, probablemente Bleb. No se observa imágenes de condensación. Pequeños nódulos presentes en estudio previo, no mayores a 2,5 mm. en ambos pulmones, sin cambios. No se observa derrame pleural. Corazón aumentado de tamaño. Calcificaciones parietales del arco aórtico
Impresión: Pequeños nódulos pulmonares sin variaciones. Leves cambios cicatriciales apicales.